Tomografía computada de tórax
Hallazgos: Tráquea y bronquios principales permeables. No se observan focos de condensación pulmonares ni nódulos sospechosos. Finas bandas parenquimatosas retractiles del lóbulo inferior izquierdo y del lóbulo medio, asociadas a leve dilatación de bronquios subsegmentarios, sin cambios. Placa pleural derechas parcialmente calcificada, sin cambios de tamaño respecto a estudio previos. Pequeños nódulos pulmonares calcificados adosadas a la superficie pleural en hemitórax derecho, sin cambios. No se observa derrame pleural ni neumotórax. Corazón de tamaño normal. Pericardio fino. Grandes vasos mediastínicos de trayecto y calibre normal. No se observan linfonodos aumentados de tamaño. Esqueleto torácico sin lesiones traumáticas ni destructivas.
Impresión: Engrosamiento pleural calcificado sin cambios significativos.